TOMOGRAFÍA COMPUTADA DE TÓRAX
HALLAZGOS: Árbol traqueo-bronquial principal permeable. No se observan imágenes de condensación ni nódulos sospechosos. Atelectasia parcial del LM y subsegmentarias de ambos lóbulos inferiores. Superficies pleurales y pericardio sin alteraciones. Corazón de tamaño normal. Grandes vasos mediastínicos de trayecto y calibre normales. Ateromatosis cálcica de vasos supra aórticos. No se observan linfonodos mediastínicos aumentados de tamaño. Esqueleto torácico sin evidencia de lesiones traumáticas ni destructivas. Incidentalmente se observan múltiples imágenes compatibles con implantes secundarios en el parénquima hepático, ascitis moderada, adenopatías mesentéricas y en el hilio hepático y calcificación de 3 mm en el seno renal izquierdo.
IMPRESIÓN DIAGNÓSTICA: Examen sin evidencia de diseminación intratoráxica de primario conocido. Ateromatosis cálcica de vasos supra aórticos.